TC de tórax

Descripción de hallazgos:
Examen limitado por artefacto de movimiento respiratorio y estudio en espiración. Vía aérea principal permeable. Condensación y atelectasia parcial del lóbulo inferior izquierdo. Pequeñas áreas de relleno alveolar en el lóbulo inferior derecho. Derrame pleural leve izquierdo. No se observa neumotórax. Grandes vasos mediastínicos de calibre y trayecto conservado. Corazón de tamaño normal. Linfonodos mediastínicos de tamaño normal. Catéter venoso izquierdo con extremo en vena innominada.